Hallazgos: Árbol traqueo-bronquial principal permeable. El nódulo en vidrio esmerilado del segmento apical del lóbulo superior derecho, no presenta cambios significativos (imagen 68). No han aparecido nuevos nódulos. Pulmones sin imágenes de condensación. Superficies pleurales y pericardio sin alteraciones. Corazón de tamaño normal. Grandes vasos mediastínicos de trayecto y calibre normales. Placas de ateroma hipodensas aórticas. Linfonodos mediastínicos sin cambios respecto a estudios previos. Esqueleto torácico sin lesiones traumáticas ni infiltrativas evidentes. Reservorio de quimioterapia en hemitórax anterior derecho, con extremo distal de catéter insinuado en aurícula derecha. Nódulos calcificados tiroideos bilaterales.
Impresión: Nódulo pulmonar apical derecho, sin cambios significativos. Nódulos tiroideos. Ateromatosis aórtica.